Informe de TC de tórax
Hallazgos: Arbol traqueo bronquial principal permeable. No se observan focos de condensación. Banda atelectásica en el lóbulo inferior izquierdo. Quiste pulmonar de 18 mm en la región subpleural del lóbulo inferior izquierdo, sin cambios. No se observa nódulos pulmonares mayores de 3 mm. Superficies pleurales y pericárdicas sin alteraciones. No se observan linfonodos mediastínicos aumentados de tamaño. Grandes vasos mediastínicos de calibre y trayecto normales. Corazón de tamaño normal. Sin lesiones óseas infiltrativas ni traumáticas evidentes.
Impresión: Sin evidencia de diseminación torácica.